Descripción de hallazgos: Examen técnicamente adecuado, con buena opacificación de la arteria pulmonar y sus ramas. No se observan defectos de llene en el árbol arterial pulmonar compatibles con trombos. Tronco de la arteria pulmonar de 25 mm de diámetro. Cámaras cardiacas de tamaño conservado, con relación VD/VI < 1. No se observa derrame pericárdico. Arteria carótida común izquierda se origina del tronco braquiocefálico. Resto grandes vasos mediastínicos sin alteraciones. Aorta torácica de calibre normal, sin evidencia de disección ni dilatación aneurismática en este estudio. Adenopatías mediastínicas de hasta 12 mm de diámetro menor paratraqueales inferiores derechos. Imágenes sugerentes de conglomerado de adenopatías subcarinales. No se observa derrame pleural. Árbol traqueo-bronquial principal permeable. Masa pulmonar cavitada, mal delimitado, de 41 mm de diámetro mayor que contacta la pleura en el segmento posterior del LSD. Nódulo pulmonar cavitado, mal delimitado, de 22 mm de diámetro mayor en el segmento superior del LID. Nódulo pulmonar sólido de 7 mm en el segmento basal anterior del LID y basal anteromedial del LII. Opacidades en vidrio esmerilado, mal definidas, hacia las bases de ambos campos pulmonares, mayor a derecha. Esqueleto torácico sin lesiones traumáticas ni infiltrativas evidentes. En cortes de abdomen superior se observa un cálculo de 5 mm y 815 UH en el polo superior del riñón izquierdo, no obstructivo.
Impresión: Examen sin evidencias de tromboembolismo pulmonar. Masa pulmonar cavitada derecha y nódulos pulmonares bilaterales asociado a adenopatías mediastínicas que en su diagnóstico diferencial sugiere considerar origen neoplásico, otra posibilidad es etiología infecciosa. Opacidades basales bilaterales en vidrio esmerilado, inespecíficas. Nefrolitiasis izquierda no obstructiva.